Informe de TC de tórax
Descripción de hallazgos: Aorta torácica de calibre y trayecto conservados en todos sus segmentos. Placas de ateroma en arco aórtico y aorta descendente, no calcificadas. Otras placas en coronarias y ramas supraaórticas también sin calcificaciones. No se observa placas ateromatosas en la raíz aórtica ni en la aorta ascendente. Troncos supraaórticos, tronco celíaco, arteria mesentérica superior, arterias renales y arteria mesentérica inferior permeables en sus orígenes. Arterias mamarias permeables, simétricas, tienen un diámetro aproximado de 3 mm. Arterias subclavias permeables. Medidas de la aorta: Segmento Medida (mm) Anillo valvular aórtico 28 x 18 Porción sinusal 32 x 30 x 30 Unión sino-tubular 26 x 29 Aorta ascendente proximal 30 x 31 Aorta ascendente distal 29 x 26 Arco aórtico transverso 24 x 25 Arco aórtico distal 22 x 23 Istmo 23 x 21 Aorta descendente 26 x 26 Aorta infradiafragmática 22 x 20 Tronco de la arteria pulmonar de 27 mm de diámetro. Corazón de tamaño normal. Linfonodos mediastínicos de tamaño normal. Pequeña adenopatía hiliar izquierda de 7 mm. Derrame pleural bilateral leve mayor a izquierda. No se observa derrame pericárdico. Árbol traqueo-bronquial principal permeable. Atelectasia parcial de los lóbulos inferiores. Sin imágenes de condensación ni nódulos mayores de 4 mm. Opacidad focal con broncograma aéreo de 6 mm en el segmento apical del lóbulo superior derecho (imagen 80). Discretas zonas parcheadas de opacidades pulmonares en vidrio esmerilado, de predominio en lóbulos superiores. Esqueleto torácico sin lesiones. Nódulo hipodenso de 7 mm en el lóbulo tiroideo derecho con una pequeña calcificación periférica. Disminución difusa de la densidad hepática. Bazo aumentado de tamaño, mide 15 cm de diámetro mayor. Pequeño quiste de 8 mm en la corteza renal izquierda.
Impresión: Ateromatosis aortocoronaria y de ramas supraaórticas. Derrame pleural bilateral leve con atelectasia parcial de lóbulos inferiores. Las opacidades pulmonares bilaterales en vidrio esmerilado pueden corresponder a pequeños focos de origen inflamatorio. Pequeña opacidad pulmonar focal del lóbulo superior derecho de naturaleza indeterminada. Pequeño nódulo tiroideo derecho. Esteatosis hepática difusa. Esplenomegalia.